TC de tórax
Hallazgos: Árbol tráqueo-bronquial principal permeable. Grandes vasos mediastínicos de trayecto y calibre normal. Pulmones bien insuflados, sin sombras de condensación ni nódulos. Bandas lineales en ambos lobulo inferiores. Leve derrame pleural izquierdo, asociado a atelectasia pasiva. Masa mediastínica redondeada de 5 cm paratraqueal derecha, compatible con adenopatías confluentes, sin cambios respecto a examen previo. Adenopatía paratraqueal inferior izquierda de 11 mm. no evidente en estudio previo. La adenopatia subclavia derecha que media 17 mm. ahora mide 14 mm. Corazón de tamaño normal. Ateromatosis calcica de la aorta. Dilatación esofágica difusa.
Impresión: Masa de adenopatías mediastínicas paratraqueal derecha, sin cambios significativos respecto a examen previo. Adenopatía paratraqueal inferior izquierda. Leve derrame pleural izquierdo.